TC de tórax

Descripción de hallazgos:
Contraste adecuado de la arteria pulmonar y sus ramas, no se identificaron defectos de llenado compatibles con trombos. Tronco de la arteria pulmonar de calibre normal, mide 24 mm. Cámaras cardíacas con adecuada relación, mínimo derrame pericárdico. Aorta permeable y de calibre normal. No se observa derrame pleural. Algunos linfonodos mediastínicos e hiliares derechos menores de 10 mm. Pequeña hernia hiatal por deslizamiento. Vía aérea principal permeable. Focos de condensación y vidrio esmerilado de distribución parcheada, peribroncovasculares y periféricos, con cierto predominio basal, que comprometen todos los lóbulos, en un porcentaje estimado en aproximadamente 25- 50%. Sin lesiones óseas de carácter agresivo.

Impresión:
Sin evidencias de tromboembolismo pulmonar. Neumonía multifocal con patrón altamente sugerente de Covid 19, concordante con el antecedente clínico. Hernia hiatal.